TOMOGRAFÍA COMPUTADA DE TÓRAX

Antecedentes clínicos de dolor torácico en control. Hallazgos Se explora dirigida dirigidamente el territorio de la arteria pulmonar y ramas principales de bifurcación, arterias lobares, segmentarias y subsegmentarias. Todos los vasos explorados presentan calibre normal, sin defectos endoluminales sugerentes de tromboembolia. Tráquea y bronquios de calibre normal, permeables. Pequeños focos de atenuación en vidrio esmerilado en el lobulo inferior derecho de distribución peribroncovascular. Densidades centrolobulillares con morfologia en arbol en brote en el segmento posterior de lóbulo superior derecho. Linfonodo intrapulmonar subpleural en lóbulo inferior izquierdo de 4 mm. Corazón de tamaño y configuración normales. Grandes vasos mediastinicos sin alteraciones. No se identifican adenopatías mediastínicas ni axilares. No pared torácica sin lesiones. No se reconocen lesiones óseas destructivas. Cambio degenerativo dorsolumbares.

IMPRESIÓN:
Examen sin evidencias de tromboembolia pulmonar. Focos de atenuacion en vidrio esmerilado y densidades centrolobulillares compatibles con proceso inflamatorio-infeccioso.